Hallazgos: Árbol traqueo-bronquial principal permeable. Ascenso del hemidiafragma derecho y bandas atelectásicas bibasales. Opacidad en banda de 4 mm de espesor en el segmento apicoposterior de lóbulo superior izquierdo. No se observa imágenes de condensación. En el segmento posteroapical del lóbulo superior izquierdo se identifica un nódulo sólido de 8 mm (103). Trazas de enfisema centrolobulillar. Linfonodos mediastínicos e hiliares de tamaño normal. No se observa derrame pleural. Grandes vasos mediastínicos de trayecto y calibre normal. La arteria pulmonar mide 23 mm de diámetro. Corazón de tamaño normal. Esqueleto torácico sin lesiones traumáticas ni destructivas.
Impresión: Nódulo pulmonar del lóbulo superior izquierdo, de naturaleza indeterminada.